Hallazgos: Tráquea y bronquios principales permeables. Discreto engrosamiento bronquial de predominio perihiliar. Moderado enfisema pulmonar centrolobulillar de predominio en lóbulos superiores, de similar cuantía a lo observado en último estudio. No se identifican focos de condensación pulmonar o nódulos mayores de 5 mm. Opacidades subpleurales lineales basales derechas, que persisten en decúbito prono. Superficie pleural y pericardio sin alteraciones. Grandes vasos mediastínicos de trayecto y calibre normales. Ateromatosis aórtica y de vasos supraaórticos. Corazón de tamaño normal. Aneurisma del septo interauricular. No se observan linfonodos mediastínicos ni hiliares aumentados de tamaño. Esqueleto óseo sin lesiones traumáticas ni de aspecto agresivo. Leve aumento difuso de tamaño de la glándula tiroides. Pequeña hernia de Bochdalek a izquierda.
Impresión: Moderado enfisema pulmonar, de similar cuantía. Leve retículo y opacidades lineales subpleurales inespecíficas.